Tomografía computada de tórax
Descripción de hallazgos: Vía aérea principal permeable. No se observa imágenes de condensación. Nódulo pulmonar calcificado de 3 mm en segmento anterior de lóbulo superior izquierdo, benigno. No se observa derrame pleural ni neumotórax. Grandes vasos mediastínicos de trayecto y calibre normales. Corazón de tamaño normal. No se observa derrame pericárdico. Linfonodos mediastínicos menores de 10 mm. Pequeña hernia diafragmática posterior izquierda con contenido adiposo.
Impresión diagnóstica: Examen sin evidencias de enfermedad pulmonar difusa.